TC de tórax
Hallazgos: Árbol traqueo-bronquial principal permeable. Pulmones adecuadamente insuflados, sin imágenes de condensación. Opacidades nodulares centrolobulillares agrupadas en segmentos basales del LII. Nódulo pulmonar de 4 mm. en lóbulo inferior izquierdo (imagen 107). Fibrosis peri-osteofitaria en el LID. Aislados quistes pulmonares de contenido aéreo y pared fina, de hasta 20 mm en el LSD y LID. Pleura sin alteraciones. No se observa derrame pleural ni pericárdico. Corazón de tamaño normal. Grandes vasos mediastínicos de trayecto y calibre normales. No se observa adenopatías mediastínicas o hiliares. Esqueleto torácico sin lesiones traumáticas ni infiltrativas evidentes. Glándula tiroides de densidad heterogénea.
Impresión: Foco de bronquiolitis en el LII. Nódulo pulmonar de aspecto indeterminado. Glándula tiroides heterogénea, se sugiere complementar con ultrasonido.